Informe de TC de tórax

Descripción de hallazgos:
Tráquea permeable. Engrosamiento parietal bronquial del superior derecho y severa disminución de calibre del bronquio lobar hasta 1 mm. Secreciones en el lumen del bronquio fuente izquierdo, que se encuentra permeable. Opacidades en vidrio esmerilado bilaterales de distribución perihiliar con respeto subpleural, mayores a derecha. No se observan quistes ni neumotórax. No se identifica condensaciones. No hay derrame ni engrosamientos pleurales. Corazón de tamaño normal. Dilatación del tronco de la arteria pulmonar, mide 32 cm de diámetro. Restantes vasos del mediastino de calibre normal, permeables. No se identifica adenopatías mediastínicas. Linfonodos cervicales inferiores derechos de hasta 14 mm. Marcada cifosis torácica, con acuñamientos dorsales medios múltiples, compatibles con fracturas compresivas de aspecto antiguo. No se identifican lesiones óseas destructivas. Sonda enteral avanzada a abdomen. Catéter yugular izquierdo con extremo distal en vena cava superior. Secuela de fractura del segundo arco costal anterior derecho con

Impresión:
Opacidades en vidrio esmerilado bilaterales, de aspecto inflamatorio. Considerar germen oportunista. Disminución de calibre del bronquio lobar superior derecho. Dilatación del tronco arteria pulmonar.